Informe de TC de tórax
Descripción de hallazgos: Traquea y bronquios principales permeables y de calibre normal. Engrosamiento difuso pared bronquial en las regiones centrales de ambos pulmones. Moderado derrame pleural bilateral mayor a izquierda, asociado a condensación y disminución de volumen de ambos lóbulos inferiores. Grandes vasos de configuración normal. En el territorio vascular pulmonar no se observan defectos de llene que sugieran embolía. Tronco de la arteria pulmonar con un diámetro límite normal superior (2,9 cm.). Corazón aumentado de tamaño a expensas principalmente de las aurículas. Leve derrame pericárdico. Ateromatosis aórtica. No se observa linfonodos hiliares o mediastínicos aumentados de tamaño.
Impresión diagnóstica: Sin hallazgos de TEP Cardiomegalia. Derrame pericárdico. Engrosamiento de paredes bronquiales bilateral que puede estar dado por edema intersticial. Derrame pleural bilateral mayor a izquierda asociado a condensación y disminución de volumen en ambos lóbulos inferiores.